TC de tórax

Antecedentes clínicos:
Neoplasia anal operada el año 2007. Vaciamiento ganglionar inguinal el 2010. Se compara con tomografía de noviembre de 2018.

Hallazgos:
Tráquea y bronquios permeables. Se ha resuelto el nódulo pulmonar del lóbulo inferior derecho descrito previamente. Persiste un nódulo paramediastínico derecho en el lóbulo superior de 5 mm, sin variaciones (imagen 71) y una opacidad nodular de morfología irregular de 7 mm adyacente a la superficie pleural mediastínica superior izquierda, también sin cambios. No han aparecido otros nódulos ni focos de condensación. Banda atelectásicas basales posteriores bilaterales. Superficies pleurales normales. Corazón y grandes vasos de tamaño normal. Vía venosa en vena cava superior. Linfonodos hiliares y mediastínicos de tamaño normal. Estructura ósea sin lesiones destructivas o infiltrativas. Cicatrices renales derechas.

Impresión diagnóstica:
Resolución del nódulo pulmonar del lóbulo inferior derecho. Nódulos paramediastínicos superiores sin cambios de tamaño.